Hallazgos: Árbol tráqueo-bronquial principal permeable. No se observa imágenes de condensación. Nódulo de 5 mm en la língula (imagen 204) y de 2 mm en el segmento anterior del lóbulo superior derecho (imagen 134). No se observa nódulos sospechosos. Pleura sin alteraciones. Corazón de tamaño normal. Pericardio sin alteraciones. Grandes vasos mediastínicos de trayecto y calibre normal. No se observa linfonodos mediastínicos aumentados de tamaño. Fracturas del 5to, 6to y 7mo cartílagos costales izquierdos cabalgadas. No se observa lesiones óseas torácicas traumáticas ni destructivas.
Impresión diagnóstica: Fracturas de cartílagos costales izquierdos cabalgadas.